Tomografía computada de tórax

Descripción de hallazgos:
Vía aérea principal permeable. No se observa focos de condensación. Nódulo pulmonar sólido de 4 mm en el segmento apical del lóbulo superior derecho (imagen 89). Pequeño nódulo ovalado de 3 mm en relación a la cisura menor, posiblemente corresponda a linfonodo intrapulmonar. No se observa derrame pleural. Grandes vasos mediastínicos de calibre conservado. Corazón de tamaño normal. No se observa derrame pericárdico. Linfonodos mediastínicos de tamaño normal. Pequeños nódulos hipodensos tiroideos. Esqueleto torácico sin lesiones destructivas.

Impresión diagnóstica:
Pequeño nódulo pulmonar derecho de naturaleza indeterminada.